Descripción de hallazgos:
Árbol traqueo bronquial principal permeable. Pulmones adecuadamente insuflados. No se observan imágenes de condensación. Leve enfisema mixto e predominio paraseptal, en ambos lóbulos superiores. Nódulo subsólido en vidrio esmerilado de 7 mm en el segmento basal lateral del lóbulo inferior derecho. Algunas opacidades basales reticulares, mayores a izquierda, que pueden estar en contexto de hipoinsuflación. Superficies pleural y pericárdica sin alteraciones. Corazón de tamaño normal. Grandes vasos mediastínicos de trayecto normales. La aorta ascendente mide 42 mm. Placas de ateroma calcificadas aortocoronarias y en ramas supraaórticas. No se observan linfonodos mediastínicos aumentados de tamaño. Esqueleto torácico sin lesiones de aspecto agresivo.

Impresión:
Leve enfisema. Nódulo pulmonar derecho en vidrio esmerilado, de naturaleza indeterminada. Se sugiere controlar. Ateromatosis aortocoronaria y de ramas supraaórticas. Leve dilatación de aorta ascendente.